TC DE TÓRAX
DESCRIPCIÓN DE HALLAZGOS: Tráquea y bronquios permeables. Opacidad de bordes irregulares con calcificaciones internas en LSD, sin cambios respecto a estudio previo. Leve enfisema paraseptal bilateral de predominio superior, mayor a derecha, similar a examen anterior. Nódulos sólidos de 4 mm (imagen 87) en segmento posterior del LSD, sin cambios. Opacidad nodular con tenue vidrio esmerilado adyacente en segmento superior (imagen 174) del LII que no estaba presente en examen previo. Nódulo solido en mediastino anterior de 10 mm, sin cambios. Corazón de tamaño normal. Grandes vasos mediastínicos de trayecto y calibre normales. Arteria vertebral izquierda presenta una variante anatómica y se origina desde el arco aórtico. No se observan linfonodos mediastínicos aumentados de tamaño. Esqueleto torácico sin lesiones traumáticas ni infiltrativas evidentes. Espondilosis dorsal.
IMPRESIÓN: Opacidad nodular en el lóbulo inferior izquierdo que no estaba presente previamente, posiblemente inflamatoria. Opacidad cicatricial apical derecha sin cambios. Enfisema paraseptal. Nódulo en mediastino anterior, sin cambios.